TOMOGRAFÍA COMPUTADA DE TÓRAX
DESCRIPCIÓN DE HALLAZGOS: Árbol traqueobronquial principal permeable. Pulmones sin imágenes de condensación, ni nódulos sospechosos. Superfcies pleurales y pericárdicas sin alteraciones. Corazón de tamaño normal. Grandes vasos mediastínicos de tamaño y calibre normal. No se observan adenopatías mediastínicas aumentadas de tamaño. Esqueleto torácico sin lesiones traumáticas ni infiltrativas evidenetes.
IMPRESIÓN: Examen sin evidencias de diseminación torácica de su enfermedad de base.